Informe de TC de tórax
Descripción de hallazgos: Árbol traqueo-bronquial principal permeable. Opacidades lineales irregulares periféricas bilaterales. No se identifican focos de condensación. Opacidades nodulares de preferencia en el segmento lingular y en el lóbulo medio, de distribución peribroncovascular. Leve engrosamiento septal de predominio en ambas bases. Engrosamiento pleural en el aspecto superior de la cisura mayor derecha. Corazón aumentado de tamaño, de preferencia en la aurícula derecha. Pericardio sin alteraciones. Grandes vasos mediastínicos de trayecto y calibre conservado. Arteria vertebral izquierda emergiendo directamente de la aorta como variante anatómica. Placas de ateroma calcificadas en el arco aórtico. Aumento de calibre y captación del contraste en la vena cava inferior y venas hepáticas, sugerentes de reflujo venoso, probablemente por insuficiencia tricuspidea. No se identifican linfonodos mediastínicos aumentados de tamaño. Pequeña hernia hiatal por deslizamiento. Cambios degenerativos multisegmentarios en el esqueleto torácico.
Impresión: Opacidades nodulares peribroncovasculares bilaterales focales en lóbulo medio y língula, posiblemente inflamatorias. Se sugiere controlar. Cardiomegalia. Leve patrón reticular periférico que puede estar en contexto de una enfermedad intersticial inicial. Pequeña hernia hiatal por deslizamiento.